HALLAZGOS: Tráquea y bronquios permeables. Pequeño traqueocele posterolateral derecho. No se observan focos de condensación ni nódulos pulmonares sospechosos. Se han resuelto los focos de bronquiolitis infecciosa de ambos lóbulos inferiores. No se aprecia derrame pleural ni pericárdico. Corazón de tamaño normal. Grandes vasos mediastínicos permeables y de calibre conservado. Reservorio de quimioterapia pectoral superficial derecho, con extremo distal de catéter en la vena cava superior. No se identifican linfonodos mediastínicos mayores a 10 mm. No se observan lesiones óseas traumáticas ni destructivas en esqueleto torácico. Dilatación del esófago torácico. Discreta ginecomastia.
IMPRESIÓN: Examen sin signos de diseminación torácica de primario conocido.